Informe de TC de tórax

Hallazgos:
Árbol tráqueo-bronquial principal permeable. Bandas atelectásicas retráctiles y material de sutura en lóbulo medio y lóbulo inferior derecho. No se observa imágenes de condensación ni nódulos sospechosos. Pleura sin engrosamiento. Derrame pleural laminar derecho residual. Corazón de tamaño normal. Calcificaciones en arco aórtico, aorta descendente y subclavia derecha. Pericardio sin alteraciones. Grandes vasos mediastínicos de trayecto y calibre normal. Esófago de calibre y trayecto normal. En su tercio medio, justo por debajo de la carina, se observa un tejido con densidad de partes blandas hipovascular en relación a la pared lateral derecha, sin compromiso del lumen, parcialmente delimitado, que no determina alteración de las estructuras adyacentes, sin infiltrarlas ni comprimirlas, mide aproximadamente 30 x 21 mm. No se observa linfonodos mediastínicos aumentados de tamaño. Espondilosis dorsal.

Impresión:
Tejido con densidad partes blandas extraluminal del esófago medio, sin caracteres tomográficos de agresividad. Atelectasias y derrame pleural laminar secuelares a derecha. Ateromatosis aórtica y supraaórtica.